TC de tórax

Hallazgos:
Vía aérea central permeable. Ascenso del hemidiafragma izquierdo. No se observan imágenes de condensación. Nódulo de 3 mm en el segmento posterior del lóbulo superior derecho, que no ha variado respecto a examen previo. No se observa derrame pleural ni neumotórax. Grandes vasos mediastínicos de trayecto y calibre normales. Corazón de tamaño normal. No se observa linfonodos mediastínicos mayores de 10 mm. Nódulo hipodenso parcialmente calcificado en el lóbulo tiroideo derecho de 7 mm. Calcificaciones parietales aórticas y de arterias coronarias.

Impresión diagnóstica:
Pequeño nódulo pulmonar derecho estable respecto a estudio previo. Ateromatosis cálcica aórtica y de arterias coronarias. Nódulo tiroideo derecho.